DESCRIPCIÓN DE HALLAZGOS:
Árbol traqueo bronquial principal permeable. Estructuras vasculares mediastínicas de trayecto y calibre normal. Calcificaciones parietales aórticas. No se observa linfonodos mediastínicos aumentados de tamaño. Cámaras cardiacas de tamaño normal. Se identifica varios nódulos pulmonares bilaterales, el de mayor tamaño de 6 mm de diámetro ubicado en el segmento lateral del lóbulo medio. No presentan variaciones con respecto a examen previo. No se han agregado nuevos nódulos pulmonares. Acentuada espondilosis dorsal.

IMPRESIÓN DIAGNÓSTICA:
Nódulos pulmonares bilaterales compatibles con metástasis, sin variaciones. Ateromatosis cálcica aórtica.